Informe de TC de tórax
Descripción de hallazgos: Se instalado tubo orotraqueal con extremo distal a 27 mm de la carina y catéter venoso central yugular derecho con extremo distal en el tercio distal de la vena cava superior. Sonda enteral a través del esófago con extremo distal avanzado a la cavidad abdominal. Examen técnicamente adecuado, con buena opacificación de arteria pulmonar y sus ramas. No se observan defectos de llene en el árbol arterial pulmonar compatible con trombos. Tronco de la pulmonar de 26 mm de diámetro. Cámaras cardíacas de tamaño conservado, con relación VD/VI < 1. Grandes vasos mediastínicos sin alteraciones. No se observan linfonodos mediastínicos aumentado de tamaño. Superficies pleurales y pericardio sin alteraciones. Árbol traqueo-bronquial principal permeable. Persisten los extensos focos de opacidades en vidrio esmerilado que comprometen todos los segmentos pulmonares, algunos condensantes. Atelectasia completa del lóbulo inferior derecho y parcial del lóbulo inferior izquierdo, no presente en estudio previo. Esqueleto torácico sin lesiones infiltrativas ni traumáticas. Colecistolitiasis.
Impresión: Examen sin evidencia tromboembolismo pulmonar. Persisten los extensos focos de opacidad en vidrio esmerilado, algunos condensantes, compatibles con neumonía por COVID-19. Atelectasias completa del lóbulo inferior derecho y parcial del lóbulo inferior izquierdo.